Informe de TC de tórax
Antecedentes clínicos: Obs tromboembolismo pulmonar.
Hallazgos: Parcial representación de la circulación pulmonar con contraste EV, lo que limita la evaluación. En éstas condiciones se observa un dudoso defecto de llene en arteria subsegmentaria anterior del lóbulo superior derecho. En el resto del territorio vascular pulmonar no se observan imágenes sugerentes de trombos. Tronco de la arteria pulmonar de calibre conservado. Corazón aumentado de tamaño. La relación VD - VI es menor de 1. Aorta torácica trayecto y calibre normal. Tráquea y bronquios permeables. Atelectasias inferiores bilaterales de predominio posterior. No se observa derrame pleural. Lesión lítica permeativa del arco posterior de la octava costilla izquierda.
Impresión: Hallazgos sugerentes de un pequeño trombo subsegmentario en el lóbulo superior derecho. Atelectasias basales bilaterales. Lesión lítica de la octava costilla izquierda compatible con metástasis.